Descripción de hallazgos:
Árbol traqueo-bronquial principal permeable. No se observa focos de condensación. Han aparecido algunas opacidades en vidrio esmerilado mal definidas en la língula, en el segmento basal lateral del lóbulo inferior derecho, y en segmento basal posterior del lóbulo inferior izquierdo. Las opacidades en vidrio esmerilado en el lóbulo superior derecho, descritas en el examen previo, actualmente de menor tamaño y densidad. No se observan nódulos de carácter sospechoso. No se identifica derrame pleural ni neumotórax. Superficies pleurales ni pericardio sin alteraciones. Corazón de tamaño normal. Grandes vasos mediastínicos de calibre y trayecto normales, con placas calcificadas en el arco aórtico. Reservorio de quimioterapia sobre músculo pectoral mayor derecho, y su catéter con extremo distal en vena cava superior. No se identifican nódulos mediastínicos aumentados de tamaño. Esqueleto torácico sin lesiones traumáticas ni infiltrativas evidentes. Cambios quirúrgicos de gastrectomía total, sin cambios.

Impresión:
Examen sin evidencias de diseminación torácica de primario conocido. Opacidades en vidrio esmerilado peribronquiales en la língula y ambos lóbulos inferiores, de aspecto inflamatorio. Opacidades en vidrio esmerilado del lóbulo superior derecho de menor tamaño en comparación con estudio previo. Ateromatosis aórtica.